Tomografía computada de tórax
Hallazgos: Árbol traqueo-bronquial principal permeable. No se observan focos de condensación. Nódulo de 14 mm, con halo en vidrio esmerilado en el segmento medial del lóbulo medio (imagen 173). También se observan otras pequeños opacidades nodulares sólidas (4), algo agrupados de entre 3 y 8 mm marginados por vidrio esmerilado, en el segmento basal posterior del lóbulo inferior izquierdo (imagen 240), no cavitados. Superficies pleurales y del pericardio sin alteraciones. Corazón de tamaño normal. Grandes vasos mediastínicos de calibre conservado. No se observan linfonodos mediastínicos mayores de 10 mm. Fracturas antiguas del 5° al 9º arcos costales derechos y del 3° y 5° arcos costales izquierdos. Esqueleto torácico sin lesiones infiltrativas.
Impresión diagnóstica: Fracturas costales antiguas bilaterales.